Tomografía computada de tórax
Antecedentes clínicos: Neoplasia de colon.
Hallazgos: Tráquea y bronquios permeables. No se observan focos de condensación ni nódulos sospechosos. Superficies pleurales normales. Corazón y grandes vasos de aspecto tomográfico normal. Vía venosa en vena cava superior. Linfonodos hiliares y mediastínicos tamaño normal. Estructura ósea sin lesiones destructivas o infiltrativas.
Impresión diagnóstica: Examen sin hallazgos sugerentes de diseminación en el tórax.